TC de tórax

Descripción de hallazgos:
Examen técnicamente adecuado, con buena opacificación de la arteria pulmonar y sus ramas. No se observan defectos de llene en el árbol arterial pulmonar compatibles con trombos. Tronco de la arteria pulmonar de 24 mm de diámetro. Cámaras cardiacas de tamaño conservado, con relación VD/VI < 1. Mínima ateromatosis parcialmente calcificada de la aorta descendente. No se observan linfonodos mediastínicos aumentados de tamaño. Superficies pleurales y pericardio sin alteraciones. Árbol traqueo-bronquial principal permeable. Pulmones sin imágenes de condensación. Nódulo sólido de 4 mm en el lóbulo medio (imagen 185). Bandas atelectásicas subsegmentarias bibasales, mayores a izquierda. Esqueleto torácico sin lesiones traumáticas actuales.

Impresión:
Examen sin evidencias de tromboembolismo pulmonar. Bandas atelectásicas subsegmentarias bibasales. Nódulo pulmonar derecho, inespecífico. Mínima ateromatosis parcialmente calcificada en aorta descendente.